TC de tórax

Descripción de hallazgos:
Tráquea permeable. Tapones mucosos de la vía aérea distal del pulmón derecho. Masa con densidad de partes blandas y bordes irregulares central en el lóbulo superior derecho, de aproximadamente 10 x 6,9 x 7,6 cm, que infiltra la arteria pulmonar derecha y el bronquio principal derecho, hasta las divisiones segmentarias, presenta realce heterogéneo tras la administración de contraste endovenoso y se extiende al hilio del mediastino, infiltrando la carina traqueal, también contacta el tercio medio del esófago y la pared lateral de la tráquea media y distal sin un plano de clivaje con estas estructuras, contacta y comprime la vena cava superior, que alcanza un diámetro transverso de 3 mm de altura de los troncos supraaórticos y no hay representación del cayado de la vena ácigos, además de la masa se extiende al tejido adiposo prevertebral derecho de T3 y T4. En el lóbulo inferior derecho, adyacentes al aspecto posterior de la masa se observa nódulos sólidos, el mayor mide 12 mm de diámetro y un área focal de relleno alveolar y vidrio esmerilado mal delimitada asociada a leve dilatación bronquiolar. Nódulo sólido subpleural de 19 mm en el segmento lateral del lóbulo medio (imagen 137), otro de 6 mm en el segmento anterior de lóbulo superior izquierdo (imagen 61) y uno de 10 mm en la língula (imagen 160). Retículo periférico en el lóbulo inferior derecho. No se observa derrame pleural ni neumotórax. Corazón de tamaño normal. Calcificaciones de arterias coronarias. No se observa derrame pericárdico. Grandes vasos mediastínicos de trayecto conservado. El tronco de la arteria pulmonar mide 19 mm, con dilatación de sus ramas, de predominio izquierdo. Ateromatosis calcificada del arco aórtico, vasos supraaórticos y aorta descendente. Tejido con densidad partes blandas de 28 x 18 mm, similar a la masa antes descrita, que rodea el origen del tronco arterial braquiocefálico derecho. Adenopatías prevascular izquierda de 9 mm, paratraqueal inferior izquierda de 9 mm, en cadena mamaria interna izquierda de 7 mm, supraclaviculares derechas e hiliares izquierdas de hasta 13 mm. Bocio mutltinodular. Áreas de osteólisis en el tercio distal del cuerpo del esternón asociado a un tejido con densidad partes blandas adyacente. Masa sólida suprarrenal derecha de 34 mm.

Impresión diagnóstica:
Masa del lóbulo superior derecho con extensión hiliar y mediastínica, según lo descrito, de aspecto neoplásico. Nódulos sólidos pulmonares bilaterales, adenopatías mediastínicas, mamarias internas e hiliares izquierdas y masa suprarrenal derecha, de aspecto metastásico. Compromiso osteolítico del cuerpo distal del esternón, de aspecto secundario. Estenosis de vena cava superior. Ateromatosis aorto-coronaria. Bocio nodular.